TC de tórax

Descripción de hallazgos:
Árbol traqueo-bronquial principal permeable. Secreciones a nivel de la tráquea y en bronquios para los lóbulos inferiores. No se observa focos de condensación. Atelectasias bibasales. Leve derrame pleural bilateral, de menor cuantía que en estudio previo, sin signos de complicación. Persiste nódulo de 8 mm en segmento superior del lóbulo inferior izquierdo (imagen 193), de menor tamaño que en estudio previo. Se ha dicho evidente nódulo de 7 mm en segmento basal posterior del lóbulo inferior izquierdo (imagen 247). Enfisema paraseptal y centrolobulillar leve. Corazón de tamaño normal. No se observa derrame pericárdico. Grandes vasos del mediastino permeables y de calibre conservado. Ateromatosis aórto-coronaria y en troncos supraaórticos. Adenopatía supra-aórtica adyacente a la arteria subclavia izquierda, de 11 mm, de leve menor tamaño. Esqueleto torácico sin lesiones infiltrativas. Catéter yugular derecho, con extremo distal en vena cava superior. Catéteres subclavio derecho e izquierdo con extremo distal insinuado en aurícula derecha. Sonda enteral con extremo distal infradiafragmatico.

Impresión:
Derrame pleural bilateral leve, de menor cuantía respecto a estudio previo. Adenopatía supra-aórtica, de leve menor tamaño. Enfisema pulmonar leve.